Tomografía computada de tórax

Descripción de hallazgos:
Árbol traqueo-bronquial principal permeable, con tubo traqueal a 24 mm de la carina. Han aumentado las atelectasias bilaterales, actualmente con mayor compromiso a izquierda, donde se observa atelectasia lobar inferior. Leve aumento del derrame pleural bilateral, siendo mayor a izquierda. No se han agregado imágenes de condensación. Han aparecido escasas pequeñas opacidades nodulares hasta la 8 mm, a modo ejemplo en lóbulo medio (imagen 124), pequeño foco en segmento anterior del lóbulo superior izquierdo (imagen 114) y otra subpleural en lóbulo superior derecho (imagen 80), Corazón aumentado de tamaño.. Pericardio sin alteraciones Grandes vasos mediastínicos de trayecto y calibre normales. Placas ateromatosas calcificadas en troncos supraaórticos, los cuales se observan elongados. Como variante anatómica la arteria vertebral izquierda nace del arco aórtico. Catéter venoso yugular derecho, con extremo distal insinuado la aurícula derecha. Sonda enteral cursando por esófago torácico con extremo distal infradiafragmático. No se observan linfonodos mediastínicos aumentados de tamaño. Resto del estudio sin cambios.

Impresión:
Han aparecido escasas pequeñas opacidades nodulares, que pudieran ser de origen inflamatorio infeccioso. Atelectasias bilaterales, con mayor compromiso del lóbulo inferior izquierdo. Leve derrame pleural bilateral, que ha aumentado a izquierda.